INFORME DE TC DE TÓRAX

HALLAZGOS:
Pulmones hipoinsuflados. Examen técnicamente adecuado, con buena opacificación de la arteria pulmonar y sus ramas. Defectos de llene en el árbol arterial pulmonar compatibles con trombos en las ramas basal posterior del lóbulo inferior derecho, y basal anteromedial y lateral del lóbulo inferior izquierdo. En este contexto las opacidades basales posteriores del lóbulo inferior izquierdo, si bien pueden estar en contexto de hipoinsuflación, podrían reflejar focos de infarto. Tronco de la arteria pulmonar de 23 mm de diámetro. Cámaras cardiacas de tamaño conservado, con relación VD/VI < 1. Grandes vasos mediastínicos sin alteraciones. No se observan linfonodos mediastínicos aumentados de tamaño. Superficies pleurales y pericardio sin alteraciones. Árbol traqueo-bronquial principal permeable. Fractura por aplastamiento del cuerpo vertebral de L2. Esqueleto torácico sin lesiones óseas agresivas. Espondilosis dorsal Marcapaso bicameral pectoral izquierdo con sondas en aurícula y ventrículo derechos. Lesión focal de aspecto quístico en el bazo.

IMPRESIÓN:
Hallazgos compatibles con tromboembolismo pulmonar con posible foco de infarto basal del lóbulo inferior izquierdo, sin evidencia de sobrecarga de cavidades cardiacas derechas. Se sugiere controlar. Espondilosis dorsal. Fractura por aplastamiento del cuerpo vertebral de L2.